Tomografía computada de tórax
Antecedentes: CA renal operado.
Hallazgos: Tráquea y bronquios permeables, de calibre conservado. Parénquima pulmonar sin focos de condensación ni nódulos sospechosos. Superficies pleurales normales, sin derrame. Grandes vasos del mediastino de trayecto y calibre normal. Corazón de tamaño normal. No se observan linfonodos hiliares o mediastínicos aumentados de tamaño. Adyacente a la aorta ascendente se observa una lesión quística de 17 mm, de contorno bien delimitado y homogénea. No se observan lesiones óseas.
Impresión: Examen sin hallazgos sugerentes de diseminación de su enfermedad del tórax. Pequeño quiste mediastínico.